Hallazgos:
Árbol traqueo-bronquial principal permeable, algunas secreciones a nivel traqueal. Persiste el engrosamiento de la pared traqueal, sin cambios. Opacidades reticulares bibasales, que en examen previo, correspondían a áreas de hipoinsuflación. No se observan imágenes de condensación. Estabilidad en tamaño del nódulo sólido de 6 mm en el segmento anterior de LSI (imagen 48). Atelectasias subsegmentarias en LM y língula. Superficies pleurales y pericardio sin alteraciones. Corazón de tamaño normal. Ateromatosis aorto-coronaria. Aumento de calibre de la arteria pulmonar y sus ramas, sin cambios. No se observan linfonodos mediastínicos aumentados de tamaño.

Impresión diagnóstica:
Control Ca de colon, con nódulo en el LSI, sin cambios respecto a examen previo. Resto sin cambios.